INFORME DE TC DE TÓRAX

DESCRIPCIÓN DE HALLAZGOS:
Examen técnicamente adecuado, con buena opacificación de la arteria pulmonar y sus ramas. No se observan defectos de llene en el árbol arterial pulmonar compatibles con trombos. Tronco de la arteria pulmonar de 29 mm de diámetro. Cámaras cardiacas de tamaño conservado, con relación VD/VI < 1. Grandes vasos mediastínicos sin alteraciones. Adenopatía paratraqueal derecha y subcarinal de hasta 14 mm. Superficies pleurales y pericardio sin alteraciones. Árbol traqueo-bronquial principal permeable. Se ha instalado un tubo traqueal el cual está bien posicionado, con extremo distal a 43 mm de la carina. Opacidad pulmonar difusa en vidrio esmerilado, consolidación periférica especialmente en regiones gravitatorio dependientes (anteriores) de ambos campos pulmonares. Respecto a estudio previo a hay franco incremento de las opacidades pulmonares. Esqueleto torácico sin lesiones. Espondilosis vertebral. Dispositivo de marcapasos bicameral ubicado en la región pectoral izquierda con extremo distal de los electrodos en la aurícula y ventrículo derechos. Catéter venoso central subclavio izquierdo del extremo distal en vena braquiocefálica ipsilateral. Se ha instalado una sonda enteral con extremo distal en fondo gástrico. Incidentalmente se identifica disminución de la densidad hepática sugerente de esteatosis

IMPRESIÓN:
Examen sin evidencias de tromboembolismo pulmonar. Aumento de opacidades pulmonares. Adenopatías mediastínicas. Esteatosis hepática.